TC de tórax

Hallazgos:
Se obtiene adecuado contraste de la arteria pulmonar, la cual presenta un diámetro de 30 mm. No observo defectos de llene sugerentes de trombos. Corazón aumentado de tamaño en forma global y en especial a expensas de la aurícula izquierda. La aorta elongada, presenta adecuado calibre, y placas de ateroma cálcico. El parénquima pulmonar adyacente a la aorta descendente elongada presenta fenómenos de atelectasia compresiva. No se observan linfonodos mediastínicos mayores a 10 mm. Árbol traqueo bronquial permeable. Hernia hiatal que mide 5.8 x 5.0 x 5.9 cm. No se observa derrame pleural ni neumotórax.

Impresión:
Examen negativo para TEP. Ateromatosis cálcica y elongación de la aorta torácica. Atelectasia segmentaria basal izquierda. Hernia hiatal.